Tomografía computada de tórax
Descripción de hallazgos: Tráquea y bronquios principales permeables. Engrosamiento bronquial, con algunos tapones mucosos asociado a nódulos centrolobulillares con opacidad de vidrio esmerilado peribronquiales y algunos con morfología de arbol en brote, predominantemente en las basees de ambos lóbulos inferiores, segmento posterior de lóbulo superior derecho y segmento apicoposterior del lóbulo superior izquierdo, compatible con un compromiso inflamatorio - Infeccioso. Algunas opacidades nodulares se observa mejor definida, sin embargo impresionan en el mismo contexto. Nódulo de 8 mm, poligonal, intracisural izquierdo, compatible con linfonodo intrapulmonar. No se observan nódulos sospechosos. Superficies pleurales y del pericardio sin alteraciones. Corazón de tamaño normal. Ateromatosis coronaria. Algunas placas calcificadas en la válvula aórtica Grandes vasos mediastínicos de calibre conservado. Placas de ateroma calcificadas aórticas y en los vasos supraaórticos. No se observan linfonodos mediastínicos mayores de 10 mm. El esqueleto torácico no se observan lesiones destructivas.
Impresión: Ateromatosis aórtica, vasos supraaórticos y coronaria.